Informe de TC de tórax
Hallazgos: Árbol traqueo-bronquial principal permeable. Pulmones adecuadamente insuflados. En ambos ápices pulmonares se identifican opacidades de aspecto cicatricial. Opacidades reticulares periféricas bilaterales, de predominio basal, asociadas a bronquiectasias por tracción, comprometiendo aproximadamente un 30% de los campos pulmonares. Imágenes aisladas de enfisema centrolobulillar. En el segmento basal posterior derecho se identifica un nódulo subpleural de 6 mm. Superficies pleurales y pericardio sin alteraciones. Corazón de tamaño normal. Grandes vasos mediastínicos de trayecto y calibre normales. Se observa algunas placas de ateroma calcificadas en arco aórtico y origen de ramas supraaórticas. No se observan linfonodos mediastínicos aumentados de tamaño. Lesiones nodulares hipodensas en lóbulo tiroideo derecho. Lesión hipodensa de 9 mm en el segmento hepático VIII. Dilatación de la vía biliar extrahepática, el colédoco mide 14 mm, sin un factor obstructivo evidente. Divertículo duodenal de 25 mm. En el tercio superior del riñón derecho se aprecia una lesión hipodensa de aspecto quístico de 9 mm. Esqueleto torácico sin lesiones.
Impresión diagnóstica: Hallazgos compatibles con enfermedad pulmonar difusa con elementos de fibrosis, posiblemente Neumonia intersticial no específica (NSIP) considerando su enfermedad de base. Nódulo en el segmento basal posterior derecho, inespecífico, posiblemente linfonodo intrapulmonar. Dilatación de la vía biliar extrahepática, sin un factor obstructivo evidente. Divertículo duodenal.